Tomografía computada de tórax
Hallazgos: Árbol traqueo-bronquial principal permeable. No observo imágenes de condensación. Persisten sin variaciones los pequeños nódulos descritos en examen previo, no mayores de 4 mm. No han aparecido nuevos nódulos. Mínimo enfisema paraseptal. Superficies pleurales y pericardio sin alteraciones. Corazón de tamaño normal. Grandes vasos mediastínicos de trayecto y calibre normal. Ateromatosis aórtica. El tronco de la arteria pulmonar mide 24 mm. No observo linfonodos mediastínicos aumentados de tamaño. Esqueleto torácico sin lesiones.
Impresión diagnóstica: Pequeños nódulos pulmonares bilaterales sin cambios.